TOMOGRAFÍA COMPUTADA DE TÓRAX
ANTECEDENTES CLÍNICOS: Obs hemorragia alveolar versus edema pulmonar agudo versus neumonía. Se compara con examen del 2 de mayo de 2019.
HALLAZGOS: Vía aérea principal permeable, secreciones a nivel de la carina y bronquio fuente derecho. Tubo traqueal a 52 mm de la carina. Ha aumentado significativamente el vidrio esmerilado difuso bilateral, agregándose engrosamiento septal liso. Atelectasia de los lóbulos inferiores. No se observa focos de condensación También ha aumentado el derrame pleural bilateral, moderado, mayor a derecha, con densidad de agua y sin signos de loculación. No se observa neumotórax. Adenopatías mediastínicas de hasta 16 mm en la región subcarinal. Sonda enteral con extremo distal en estómago. Se instalado catéter yugular izquierdo, con extremo distal en vena cava superior. Corazón y vasos del mediastino sin variaciones. Leve ascitis. Resto sin variaciones significativas.